TC DE TÓRAX

HALLAZGOS:
Examen con artefactos de hipoinsuflación pulmonar y movimiento respiratorio. Vía aérea central permeable. Se ha retirado el tubo traqueal. Persiste la atelectasia completa del lóbulo inferior izquierdo, con ocupación bronquial. Atelectasia parcial de la língula. Aumento del compromiso atelectásico del lóbulo inferior derecho. Persisten sin cambios significativos el número y tamaño los múltiples nódulos sólidos pulmonares bilaterales, de distribución aleatoria y predominantemente periféricos, los de mayor tamaño de hasta 15 mm. Estos nódulos respecto a control previo muestran disminución de la cavitación. Derrame pleural bilateral, leve a derecha y moderado a izquierda, este último ha aumentado en cuantía y muestra signos de loculación hacia el aspecto posterolateral del hemitórax superior. No se observa neumotórax. Grandes vasos mediastínicos de calibre conservado. Calcificaciones parietales aórticas y coronales. Corazón de tamaño normal. No se observa derrame pericárdico. No se identifica linfoma mediastínico mayor de 10 mm. Pequeñas adenopatías pericardio frénicas, posiblemente reactivas. Sonda enteral avanzada a abdomen. Catéter yugular derecho con extremo distal en vena cava superior. Secuela de fractura quinto y sexto arco costales anteriores derechos. Aumento del espacio articular, esclerosis y fenómenos erosivos subcondrales en articulación manubrio esternal, no asociadas a cambios inflamatorios de partes blandas adyacentes.

IMPRESIÓN:
Estabilidad de los nódulos pulmonares bilaterales, de distribución y características sugerentes de embolia séptica. Atelectasia completa lobar inferior izquierda y parcial de língula y del lóbulo inferior derecho. Derrame pleural bilateral, leve a derecha y moderado a izquierda, este último ha aumentado y muestra signos de loculación.. Cambios en articulación manubrio esternal, pueden estar en contexto de artropatía inflamatoria. Resto sin variaciones significativas